Tomografía computada de tórax
Hallazgos: La arteria pulmonar y sus ramas principales, lobares, segmentarias y subsegmentarias se encuentran de calibre normal sin imágenes de trombo. Aorta torácica de calibre normal, levemente elongada, con algunas calcificaciones parietales a nivel del arco aórtico. Troncos supra aórticos permeables. Corazón de tamaño normal, no hay derrame pericárdico. No observo linfonodos mediastínicos mayores de 10 mm. Árbol traqueo bronquial de calibre normal y permeable, con pequeño divertículo traqueal póstero lateral derecho de 6 mm. Volúmenes pulmonares conservados. Imágenes de aspecto cicatricial apicales bilaterales. No observo nódulos, masas ni imágenes de condensación. Leve derrame pleural bilateral.
Impresión: Examen negativo para TEP. Leve derrame pleural bilateral, con imágenes cicatriciales en ambos ápices pulmonares. Ateromatosis aórtica.